TC DE TÓRAX

HALLAZGOS:
Árbol traqueo bronquial principal permeable. Nódulo de 3 mm en el segmento basal posterior del lóbulo inferior derecho. Nodulo de 2 mm en segmento medial del lobulo medio. Nódulos de 5 y 4 mm respectivamente en los segmentos basales antero medial y posterior del lóbulo inferior izquierdo. Finas densidades lineales basales izquierdas, de aspecto atelectásico. Superficies pleurales y pericardio sin alteraciones. Corazón de tamaño normal. Grandes vasos mediastínicos de trayecto y calibre conservados. No se observan linfonodos mediastínicos aumentados de tamaño. Esqueleto torácico sin lesiones. Desde la unión del tercio medio y distal del esófago hasta la unión gastroesofágica se identifica engrosamiento parietal concéntrico, de aspecto neoplásico, de hasta 6 mm de grosor, en una extension de 5 cm.

IMPRESIÓN:
Engrosamiento parietal concéntrico, de aspecto neoplásico del tercio distal del esófago. Nódulos pulmonares bilaterales de naturaleza indeterminada.